Hallazgos:
Vía aérea central permeable. Numerosos nódulos pulmonares bilaterales, que respecto a estudio previo, en general presentan un mayor grado de cavitación, y algunos han disminuido de tamaño, p.ej. un nódulo del lóbulo inferior izquierdo mide 12 mm versus 14 mm en estudio previo (imagen 127). Un nódulo periférico del lóbulo inferior derecho mide 11 mm versus 15 mm en estudio previo. No observo nuevos nódulos pulmonares. No hay lesiones óseas destructivas en el tórax. Corazón y grandes vasos del mediastino son de calibre y trayecto normal, no hay adenopatías mediastínicas. Reservorio subcutáneo en pared torácica superior derecha con extremo de catéter en la vena cava superior. No hay derrame pleural ni pericárdico.

Impresión:
Neoplasia diseminada, con múltiples nódulos pulmonares, que respecto al estudio previo han disminuido de tamaño y presenta un mayor grado de cavitación.